Hallazgos: Aorta torácica de trayecto conservado en todos sus segmentos. Se aprecian un defecto de llene fusiforme de la aorta torácica de hasta T7 hasta la emergencia de las arterias renales, con aspecto de trombos (placas de ateroma) no calcificados. Tronco de la arteria pulmonar de 26 mm de diámetro. Defecto de llene en las ramas para el segmento basal posterior y para segmento basal lateral del lóbulo inferior derecho compatible con trombo embolismo pulmonar. Ausencia de realce del parénquima atelectásico basal derecho, lo que puede reflejar infarto pulmonar. Corazón aumentado de tamaño. Presenta un trombo en la aurícula derecha de 18 mm apreciándose también otras trombos en VD predominantemente en el aspecto más apical. Pericardio sin alteraciones. Linfonodos mediastínicos de tamaño normal. Árbol traqueo-bronquial principal permeable. Derrame pleural bilateral Atelectasia casi completa de ambos lóbulos inferiores respetando ambos lados el segmento basal anterior y parte del lateral. No se observa imágenes de condensación ni nódulos. Esqueleto torácico sin lesiones traumáticas ni destructivas evidentes.
Impresión: Tromboembolismo pulmonar asociado a trombos en aurícula y ventrículo derechos. No hay signos de sobrecarga ventricular derecha. Cardiomegalia. Posible infarto pulmonar basal posterior y lateral derechos. Derrame pulmonar bilateral asociado a atelectasias casi completa del lóbulo inferior izquierdo